Informe de TC de tórax

Antecedentes clínicos:
Control de nódulo pulmonar.

Descripción de hallazgos:
El nódulo pulmonar de lóbulo superior izquierdo no presenta cambios de morfología ni tamaño. No han aparecido otros nódulos. No se observan focos de condensación. Superficies pleurales normales. Corazón y grandes vasos sin cambios. Aumento de calibre de la arteria pulmonar y sus ramas segmentarias. Linfonodos hiliares y mediastínicos de tamaño normal. Estructura ósea sin lesiones.

Impresión:
Nódulo pulmonar sin variaciones. Signos de hipertensión pulmonar.